TC de tórax
Hallazgos: Árbol tráqueo bronquial principal permeable. En el segmento medial del lóbulo medio se observa nódulo sólido de 16 mm, de contorno lobulado, bien delimitado, con broncograma aéreo (imagen 171). En segmento basal lateral del lóbulo inferior derecho se observa nódulo de 4 mm (imagen 215). Varios nódulos sólidos subpleurales, el mayor de los cuales mide 4 mm en el segmento basal anteromedial del lóbulo inferior izquierdo (imágenes 156,161, 192, 168, 215, 131). Sin focos de condensación evidentes ni derrame pleural. Foco de vidrio esmerilado periostiofítico en la región medial del lóbulo inferior derecho, posiblemente cambios fibróticos. Corazón de tamaño normal. Calcificaciones en el plano valvular aórtico y arterias coronarias. Grandes vasos mediastínicos de trayecto y calibre conservados. Placas de ateroma parcialmente calcificadas aórticas. Adenopatía de 6 mm en la cadena mamaria interna derecha. No se observa otros linfonodos mediastínicos de tamaño mayor a 10 mm. Esqueleto óseo sin lesiones infiltrativas evidentes. Secuelas de fracturas costales anteriores bilaterales.
Impresión: Nódulo pulmonar de aspecto neoplásico del lóbulo medio, que puede corresponder a primario pulmonar o a metástasis. Pequeños nódulos subpleurales bilaterales de naturaleza indeterminada. Adenopatía en cadena mamaria interna derecha. Ateromatosis aortocoronaria.